INFORME DE TC DE TÓRAX
DESCRIPCIÓN DE HALLAZGOS: Árbol tráqueo-bronquial principal permeable. Leve disminución del lúmen de la traquea y desplazamiento a derecha. Bocio tiroideo izquierdo que ingresa a cavidad torácica con extremo distal que llega hasta la altura del borde inferior de la articulación esternoclavicular, adyacente la vena innominada, arteria subclavia y carótida izquierda. Desplaza las estructuras vecinas sin invadirlas. Grandes vasos mediastínicos de trayecto y calibre normal. Pulmones bien insuflados, sin imágenes de condensación ni nódulos. No se observa derrame pleural. No se observa linfonodos mediastínicos aumentados de tamaño. Corazón de tamaño normal.
IMPRESIÓN: Bocio endotorácico con extremo distal medial a la clavícula izquierda. Leve disminución del lúmen de la traquea